Hallazgos:
Árbol traqueo-bronquial principal permeable. Atelectasia subsegmentaria basal izquierda. Pulmones adecuadamente insuflados, sin imágenes de condensación. Nódulo sólido de 8 mm en el segmento medial del lóbulo medio (imagen 229). Superficies pleurales y pericardio sin alteraciones. Corazón de tamaño normal. Ateromatosis aortica leve. Grandes vasos mediastínicos de trayecto y calibre normales. Múltiples adenopatías cervicales inferiores de hasta 10 mm, supraclaviculares bilaterales de hasta 13 mm, en cadena mamaria interna de hasta 12 mm, axilares de hasta 20 mm, subaórtica de hasta 11 mm, subcarinal de hasta 20 mm, adenopatía paratraqueales de 11 mm, hiliares bilaterales, linfonodo paracardíaco de 7 mm. Esqueleto torácico sin lesiones traumáticas ni infiltrativas evidentes. Nódulo tiroideo derecho de 19 mm.

Impresión diagnóstica:
Múltiples adenopatías mediastínicas, axilares, supraclaviculares y cervicales compatibles con trastorno linfoproliferativo. Nódulo pulmonar derecho, inespecífico. Ateromatosis aortica. Nódulo tiroideo.